TC DE TÓRAX

HALLAZGOS:
Árbol traqueo-bronquial principal permeable. Pulmones hipoinsuflados. Extensas opacidades en vidrio esmerilado bilaterales, de distribución peribroncovascular y periférica, asociadas a pequeños focos de condensación y bandas parenquimatosas bibasales Superficies pleurales y pericardio sin alteraciones. Corazón de tamaño normal. Tronco de la arteria pulmonar dilatado, mide 32 mm de diámetro. Vasos supraaórticos elongados y tortuosos. Ateromatosis aórtica parcialmente calcificada. No se observan linfonodos mediastínicos ni axilares aumentados de tamaño. Esqueleto torácico sin lesiones infiltrativas ni traumáticas.

IMPRESIÓN DIAGNÓSTICA:
Hallazgos altamente sugerentes de neumonía por COVID-19. Leve dilatación del tronco de la arteria pulmonar, inespecífico